DESCRIPCIÓN DE HALLAZGOS:
Tráquea y bronquios principales permeables, de calibre normal. Parénquima pulmonar de estructura normal. Se identifican focos múltiples de aumento de la densidad en vidrio esmerilado en los lóbulos superiores de ambos pulmones, con mayor predominio en el lado izquierdo y hacia anterior. No se identifica nódulos pulmonares mayores de 3 mm. No se observa derrame pleural. Grandes vasos de trayecto normal. La aorta ascendente mide 34 mm y la descendente 21 mm. El tronco de la arteria pulmonar mide 28 mm. Corazón de tamaño normal. Pericardio sin alteraciones. Linfonodos mediastínicos, hiliares y parietales normales. Cortes abdominales muestran hidronefrosis leve y una litiasis puntiforme a derecha.

IMPRESIÓN DIAGNÓSTICA:
Los hallazgos sugieren neumonia por germen oportunista, como primera posibilidad por Pneumocystis.